Descripción de hallazgos:
Árbol traqueo-bronquial principal permeable. Engrosamiento difuso de las paredes bronquiales. Pulmones sin imágenes de condensación. Engrosamiento pleuropulmonar apical, con pequeñas calcificaciones, de aspecto residual. Nódulo casi completamente calcificado de 14 mm en el segmento ápico posterior del lóbulo superior izquierdo. (imagen 79). Nódulo pulmonar menor a 2 mm en el segmento basal posterior del lóbulo inferior izquierdo (imagen 240, serie 3) y de 4 mm en el segmento lateral del lóbulo medio (imagen 236). Pequeños nódulos pulmonares bilaterales calcificados, benignos. Tenue en las opacidades reticulares periféricas bibasales. Leve enfisema paraseptal en lóbulos superiores. No se identifica derrame pleural. Corazón de tamaño normal. Pericardio sin alteraciones. Ateromatosis de arterias coronarias. Grandes vasos mediastínicos de trayecto y calibre normales. No se observa linfonodos mediastínicos aumentados de tamaño. Algunos linfonodos mediastínicos calcificados. Esqueleto torácico sin lesiones infiltrativas evidentes. Deformidad del tercer arco costal anterior izquierdo, que pudiera ser postraumático.

Impresión:
Nódulo pulmonar del lóbulo superior izquierdo, posiblemente secuelar. Nódulos pulmonares bilaterales de naturaleza indeterminada. Mínimo enfisema pulmonar. Fino retículo subpleural bilateral que puede traducir enfermedad intersticial inicial. Ateromatosis de arterias coronarias.